Hallazgos:
Árbol traqueo bronquial principal de calibre conservado y permeable. No se identifican masas pulmonares ni zonas de condensación. Nódulo de 4 mm adyacente a la pleura en el segmento apical del lóbulo superior derecho. No hay derrame pleural ni neumotórax. Aorta torácica, tronco de arteria pulmonar y troncos arteriales supraaórticos de calibre normales. Finas calcificaciones parietales aórticas. Corazón de tamaño normal, sin derrame pericárdico. No se identifican adenopatías mediastínicas.

Impresión diagnóstica:
Nódulo pulmonar derecho de naturaleza indeterminada. Ateromatosis calcica aortica.